Tomografía computada de tórax
Hallazgos: Tubo endotraqueal insinuado en bronquio fuente derecho. Vía aérea principal permeable. Moderado derrame pleural a derecha y leve a izquierda, con densidad de agua, sin signos de loculación, de similar cuantía. Atelectasia completa de los lóbulos inferiores y parcial del lóbulo medio. Otras atelectasias subsegmentarias del lóbulo superior derecho y de la língula. Tenue foco de menor realce redondeado central en el segmento basal posterior del lóbulo inferior derecho atelectásico, de aproximadamente 28 mm. Corazón aumentado de tamaño a expensas de cavidades derechas y aurícula izquierda. Pericardio fino. Grandes vasos mediastínicos de trayecto y calibre normal, permeables. Placas ateroma calcificadas y no calcificadas de la aorta. Tronco de la arteria pulmonar dilatado, mide 35 mm. Catéter venoso central yugular derecho con extremo distal en vena cava superior. No se observan linfonodos aumentados de tamaño. Fracturas costales bilaterales, del 2º al 9º arco derecha y del 3° al 7º a izquierda, a derecha del cuarto al octavo arco desplazadas y asociadas a hematomas del plano muscular adyacente. Fractura no desplazada de la cortical anterior del tercio proximal del cuerpo del esternón. Cambios degenerativos de la columna dorsal. Sin lesiones óseas de carácter agresivo. Tiroides aumentada de tamaño. Sonda enteral avanzada a estómago. Signos de edema de las partes blandas de la pared toracoabdominal posterolateral inferior.
Impresión diagnóstica: Fracturas costales bilaterales, según lo descrito, a derecha las desplazadas asociadas a hematomas de la pared torácica. Fractura no desplazada del cuerpo esternal. Tubo traqueal en posición baja. Cardiomegalia y signos de hipertensión pulmonar. Bocio difuso. Resto del estudio sin cambios significativos.